Informe de TC de tórax
Descripción de hallazgos: Vía aérea principal permeable. No se observan focos de condensación. Bandas atelectásicas en lóbulo inferior derecho y língula. Tenues opacidades en vidrio esmerilado en el lóbulo superior derecha, inespecífica. Algunos nódulos pulmonares bilaterales menores de 5 mm. No se observa derrame pleural. Grandes vasos mediastínicos de calibre conservado, con placas de ateroma calcificadas parietales aórticas y en troncos supraaórticos. Corazón de tamaño conservado. Linfonodos mediastínicos de tamaño normal. Nódulos hipodensos tiroideos derechos de hasta 9 mm.
Impresión diagnóstica: Pequeños nódulos pulmonares bilaterales de naturaleza indeterminada. Ateromatosis cálcica aórtica y de troncos supraaórticos. Pequeños nódulos tiroideos derechos.